INFORME DE TC DE TÓRAX

HALLAZGOS:
Traquea y bronquio principal izquierdo permeables. Bronquio derecho principal permeable. Existe una amputación abrupta de los bronquios para los lóbulos medio e inferior derechos por una masa de aspecto neoplásico que determina una condensación atelectásica de dichos lóbulos. Además existe moderado derrame pleural ipsilateral. Existen nódulos de aspecto metastásico en ambos campos pulmonares, el de mayor tamaño en el segmento superior del LII mide 26 mm de diámetro mayor. Cambios postquirúrgicos de lobectomía superior izquierda. Superficies pleurales izquierda y pericardio sin alteraciones. Corazón de tamaño normal. Tronco de la arteria pulmonar de diámetro normal , mide 26 mm de diámetro. Los otros grandes vasos mediastínicos son de trayecto y calibre normales. Linfonodo subcarinal de 15 mm de diámetro. No se observan otros linfonodos mediastínicos aumentados de tamaño. Disminución de altura de cuerpo vertebral dorsal bajo, sugerente de fractura por acuñamiento. No se identifican otras lesiones oseas de aspecto destructivo. Suturas metálicas de estereotomía media continuas. Incidentalmente se aprecia colelitiasis .

IMPRESIÓN DIAGNÓSTICA:
Masa de aspecto neoplásico en lóbulo inferior derecho que ocluye de forma abrupta bronquios para LID y LM con atelectasia secundaria. Moderado derrame pleural derecho. Nodulos pulmonares bilaterales de aspecto metastásico. Cambios postquirúrgicos de lobectomía izquierda. Fractura por acuñamiento dorsal baja. Colelitiasis.